Tomografía computada de tórax

Descripción de hallazgos:
Árbol traqueo-bronquial principal permeable. No se observa imágenes de condensación. Vidrio esmerilado bilateral difuso de distribución central, levemente mayor a derecha. Enfisema paraseptal leve. Nódulo solido de 4 mm en el segmento lingular superior (imagen 161) Pequeños nódulos bilaterales de entre 2-3 mm (Imagen 126, 128, 146). No se observa nódulos sospechosos. Superficies pleurales y pericardio sin alteraciones. Corazón de tamaño normal. Grandes vasos mediastínicos de trayecto y calibre normales. Linfonodos mediastínicos e hiliares derechos aumentados de tamaño hasta 12 mm de diámetro menor. Esqueleto torácico sin lesiones traumáticas ni infiltrativas evidentes.

Impresión diagnóstica:
Patrón de vidrio esmerilado bilateral compatible con infección por germen oportunista. Adenopatías hiliares y mediastínicas. Enfisema pulmonar leve.